Informe de TC de tórax
Hallazgos: Presente clínico: Disnea. Hallazgos. Tráquea y bronquios principales permeables. Discreto aumento grosor de las paredes de bronquios segmentarios y subsegmentarios. No se identifican nódulos pulmonares sospechosos mayores de 5 mm de diámetro. Estructuras vasculares mediastínicas de trayecto y calibre normales. No se observa linfonodos mediastínicos aumentado de tamaño. Corazón de tamaño normal. Pericardio fino. Superficie pleural lisa. Discreto aumento de tamaño de la glándula tiroides.
Impresión: Discreto aumento de grosor de las paredes bronquiales de aspecto inespecífico. Bocio.